TC de tórax

Hallazgos:
Tráquea y bronquios permeables y de calibre normal. En el segmento anterior del lóbulo superior derecho se observa una masa de 3.2 x 3.5 cm., con densidad de partes blandas asociado a aumento de densidad en vidrio esmerilado del parénquima adyacente, cuya región superior contacta con la superficie pleural. En relación a los bronquios para los segmentos superior y posteriores del lóbulo inferior izquierdo se observa una gruesa banda parenquimatosa lineal de 9 mm. de grosor, con retracción del parénquima adyacente y algunas espículas. Nódulo de 4 mm. en el segmento ápico posterior del lóbulo superior izquierdo. Superficies pleurales normales. Grandes vasos de configuración y calibre conservado. La aorta ascendente mide 35 mm. y la descendente 30 mm. El tronco de la arteria pulmonar principal mide 28 mm. Placas de ateroma calcificadas en aorta y arterias coronarias. Corazón de tamaño normal. Linfonodos mediastínicos de tamaño normal.

Impresión diagnóstica:
Masa del lóbulo superior derecho y gruesa banda parenquimatosa en el lóbulo inferior izquierdo, los cuales plantean la posibilidad de lesiones infecciosas o inflamatorias (COP). En el diagnóstico diferencial se puede mencionar una enfermedad neoplásica. Se sugiere control. Arterioesclerosis aórtica y coronaria.